ANTECEDENTES CLÍNICOS: Derrame pleural izquierdo. Se dispone de TC de tórax con contraste 16/02/19 para comparar.
HALLAZGOS: Aorta ascendente y raíz aórtica de calibre normal, con diámetro de aorta tubular ascendente de 33mm, sin cambios. Endoprótesis aórtica a nivel del cayado y aorta descendente proximal, con pequeña endofuga tipo IA adyacente a la región proximal de la prótesis, de leve mayor tamaño (de 5 a 8 mm). El diámetro máximo de la aorta a este nivel ha aumentado de 62 a 64 mm. Disección aórtica tipo B con trombosis parcial del falso lumen en segmento proximal y flap de disección residual, no presentan cambios. El restante del lumen falso se encuentra permeable, sin cambios de calibre. Tronco celíaco, arteria mesentérica superior y arteria renal derecha permeables, nacen del lumen verdadero, sin cambios respecto estudio previo. Signos de trombosis venosa crónica parcial yugular interna izquierda, sin variaciones. Árbol traqueobronquial principal permeable. Ascenso de cúpula diafragmática izquierda asociado a atelectasias basales ipsilaterales, sin cambios. No se observan imágenes de condensación ni nódulos pulmonares. Superficies pleurales y pericardio sin alteraciones, no se observan derrame pleural. Corazón en posición central en el tórax, aumentado de tamaño con leve dilatación ventricular izquierda. Calcificaciones en arterias coronarias. Los vasos mediastínicos supraaórticos se encuentran permeables, sin cambios respecto a estudio previo. Arteria pulmonar de calibre normal. Linfonodo subaórtico de 16 mm, sin cambios. Espondilosis dorsal, sin lesiones destructivas ni infiltrativas. Persisten imágenes quísticas simples en ambos lóbulos hepáticos. Imagen de cuerpo extraño hiperdenso en el tejido adiposo subcutáneo de la región pectoral izquierda.
IMPRESIÓN DIAGNÓSTICA: No se observa derrame pleural. Disección aórtica tipo B tratada con endoprótesis, con pequeña endofuga tipo IA, con leve mayor calibre de la aorta a este nivel. Resto del examen sin variación respecto estudio previo.